Tomografía computada de tórax

Hallazgos:
Arteria pulmonar de calibre normal, adecuadamente contrastada. Se observan defectos de llene en arterias para el lóbulo medio e inferior y para el segmento apical del lóbulo superior derecho. Corazón de tamaño normal, con relación VD/VI menor de 1. No se observa linfonodos mediastínicos aumentados de tamaño. Aorta permeable de calibre normal. Árbol tráqueo-bronquial principal permeable. Pulmones bien insuflados, imágenes de relleno alveolar parcialmente confluentes en segmento basal lateral del lóbulo inferior derecho. No se observa derrame pleural.

Impresión:
Tromboembolismo pulmonar en arterias para lóbulo medio e inferior derechos y segmento apical del lóbulo superior derecho. Opacidades parenquimatosas en lóbulo inferior derecho.